INFORME DE TC DE TÓRAX

HALLAZGOS:
Se obtuvo adecuada opacificación de territorio arterial pulmonar con la inyección de contraste endovenoso. Hay abundante artefacto de movimiento respiratorio, lo que limita el estudio. En estas condiciones se observa adecuada permeabilidad hasta el nivel segmentario. El tronco de la arteria pulmonar de calibre normal. Bazo de tamaño normal. Pericardio fino. No observo derrame pleural. En los segmentos basales de ambos lóbulos inferiores se observa focos de relleno alveolar, sin observar imágenes de cavitación. Hay un foco de aumento de la densidad en vidrio esmerilado periférico en el segmento anterior del lóbulo superior derecho. En el mediastino la aorta presenta abundantes calcificaciones parietales, es tortuosa. Arteria pulmonar de calibre normal. En forma incidental se observa una calcificación alargada por debajo de la clavícula izquierda. Glándula tiroides aumentada de tamaño.

IMPRESIÓN DIAGNÓSTICA:
Sin evidencias de tromboembolismo pulmonar. Focos de condensación en ambos lóbulos inferiores. Calcificación heterotópica infraclavicular izquierda. Bocio.